HALLAZGOS:
Examen técnicamente adecuado, con buena opacificación de la arteria pulmonar y sus ramas. No se observan defectos de llene en el árbol arterial pulmonar compatibles con trombos. Tronco de la arteria pulmonar de 20 mm de diámetro. Cámaras cardiacas de tamaño conservado, con relación VD/VI < 1. No se observa derrame pericárdico. Calcificaciones coronarias. Grandes vasos mediastínicos de trayecto y calibre normales. Escasas placas ateromatosas calcificadas aórticas. No se observan linfonodos mediastínicos aumentados de tamaño. Linfonodo hiliar derecho aumentado de tamaño. No se identifica derrame pleural ni neumotórax. Pequeñas placas pleurales calcificadas en el tercio inferior del hemitórax derecho. Árbol traqueo-bronquial principal permeable. Pulmones sin imágenes de condensación. Nódulo sólido de 6 mm en el segmento anterior del lóbulo superior derecho (imagen 133) y de 8 mm en el lóbulo medio (imagen 155). Áreas de retículo subpleural en zonas declive, probablemente por fenómenos hipoventilatorios. Cambios degenerativos dorsales multisegmentarios.

IMPRESIÓN:
Examen sin evidencias de tromboembolismo pulmonar. Nódulos pulmonares derechos, inespecíficos. Placas pleurales calcificadas a derecha, pueden estar en contexto de Asbestosis. Correlacionar con antecedentes clínicos. Ateromatosis aórtica y coronaria.